Tomografía computada de tórax

Hallazgos:
Cáncer testicular en control, última tomografía para comparar de enero de 2019. Hallazgos. Vía aérea principal permeable. No se observa focos de condensación ni nódulos pulmonares, tampoco derrame pleural. Grandes vasos mediastínicos permeables y de calibre normal. Corazón con discreta dilatación del VI, no se observa derrame pericárdico. Linfonodos mediastínicos e hiliares de tamaño normal. Signos de hiperplasia tímica leve. Sin lesiones óseas de carácter agresivo.

Impresión diagnóstica:
Sin evidencia de diseminación torácica. Leve dilatación ventricular izquierda.